Informe de TC de tórax
Hallazgos: Árbol traqueo-bronquial principal permeable, con algunas secreciones en tráquea y bronquios fuentes. Engrosamiento difuso de las paredes bronquiales. Tenue patrón en mosaico pulmonar bilateral, con áreas parcheadas de vidrio esmerilado y áreas hipodensas con menor número de estructuras vasculares. Nódulo sólido de 11 mm en el segmento basal posterior del lóbulo inferior izquierdo (imagen 166). Pequeños nódulos menores de 3 mm bilaterales (67, 88, 94, 113, 117, 132, 151). Opacidad focal alargada con leve retracción de la pleura adyacente en el segmento superior del lóbulo inferior izquierdo, de aspecto cicatricial. No se observa derrame pleural ni pericárdico. Corazón de tamaño normal. Ateromatosis coronaria. Tronco de la arteria pulmonar de calibre normal. Ateromatosis aortica y de vasos supraaórticos. Linfonodos mediastínicos de hasta 10 mm. Esqueleto torácico sin lesiones destructivas. Secuela traumática del quinto arco costal anterior derecho. Pequeña hernia hiatal por deslizamiento.
Impresión: Signos sugerentes de de bronquiolitis constrictiva. Nódulo sólido del lóbulo inferior izquierdo de naturaleza indeterminada. Se sugiere controlar en 3 meses. Ateromatosis aorto-coronaria. Pequeña hernia hiatal.